HALLAZGOS: Exam0en técnicamente adecuado, con buena opacificación de la arteria pulmonar y sus ramas. No se observan defectos de llene en el árbol arterial pulmonar compatibles con trombos. Tronco de la arteria pulmonar de normal calibre, mide 27 mm de diámetro. Cámaras cardiacas de tamaño conservado, con relación VD/VI menor a 1. Ateromatosis mixta aortica y de vasos supraaórticos. No se observan linfonodos mediastínicos aumentados mayores de 10 mm. Superficies pleurales y pericardio sin alteraciones. Árbol traqueo-bronquial principal permeable. Alteración de la morfología del parénquima pulmonar, con extensos cambios fibróticos, sin cambios. Esqueleto torácico sin lesiones.
IMPRESIÓN DIAGNÓSTICA: Examen sin evidencias de tromboembolismo pulmonar. Enfermedad intersticial difusa con patrón UIP.